HALLAZGOS:
Nódulo pulmonar sólido de 4 mm en el segmento basal lateral del lóbulo inferior derecho y otros dos nódulos de 3 y 4 mm en el lóbulo medio, estables respecto a estudio previo. Arbol tráqueo bronquial principal permeable. Pulmones sin imágenes de condensación. Bula subpleural basal derecha de 4 cm asociada a bandas de aspecto cicatricial en lóbulo inferior derecho sin cambios. Superficies pleurales y pericardio sin alteraciones. Corazón de tamaño normal. Grandes vasos mediastínicos de trayecto y calibre normales. El tronco de la arteria pulmonar mide 27 mm. No se observa linfonodos mediastínicos aumentados de tamaño. No se observa lesiones óseas de aspecto agresivo. Pequeño nódulo tiroídeo hipodenso izquierdo sin cambios significativos respecto a estudio previo.

IMPRESIÓN:
Nódulos pulmonares derechos estables.